Tomografía computada de tórax

Hallazgos:
Se identifica solución de continuidad en el aspecto lateral de la pared del estomago ascendido, con salida de contraste a la cavidad pleural asociado a leve neumatosis gástrica de la pared adyacente. En la cavidad pleural se observa moderada cantidad de gas y contenido gástrico formando un nivel. Ha disminuido levemente de tamaño la colección aérea en mediastino superior. Se mantiene empiema pleural a derecha con pig tail en colección aérea en la región anterior, sin relación con la porción líquida. Aumento de la condensación del segmento superior del LID. Bandas atelectasicas bibasales. Árbol tráqueo-bronquial principal permeable. Grandes vasos mediastínicos de trayecto y calibre normal. Vía venosa central en vena cava superior. No se observa linfonodos mediastínicos aumentados de tamaño. Corazón de tamaño normal. Leve enfisema de pared torácica derecha. Sonda enteral en estomago.

Impresión:
Perforación parietal del estomago ascendido y prolapsado en cavidad torácica derecha con fístula gastropleural. Resto del examen sin cambios significativos.